TC de tórax
Hallazgos: Estudio limitado parcialmente por artefacto de movimiento. Árbol traqueobronquial principal permeable. Pequeño foco de condensación nodular en segmento superior del lóbulo inferior derecho. Tenues áreas de vidrio esmerilado peribroncovascular y pequeños nódulos centrolobulillares en el lóbulo medio. Atelectasias en ambas bases pulmonares. Engrosamiento liso bilateral de los septos. Pequeño nódulo sólido de 5 mm en el segmento superior del lóbulo inferior derecho. Derrame pleural bilateral leve, sin signos de loculación. Tronco arterial pulmonar aumentado de calibre, mide 32 mm. Aorta ascendente de 30 mm de diámetro. Finas placas ateromatosas en el arco. Yugular izquierda de aspecto filiforme, pudiera traducir trombosis antigua. Corazón de tamaño conservado. Pericardio sin alteraciones. No se observan linfonodos mediastínicos aumentados de tamaño. No se identifican lesiones óseas destructivas en el esqueleto torácico. Cambios degenerativos en columna. Lóbulo tiroideo izquierdo aumentado de tamaño, con extensión intratorácica, determinada por una lesión hipodensa de 32 x 39 mm.
Impresión diagnóstica: Foco de condensación nodular en lóbulo inferior derecho y nódulos centrolobulillares en lóbulo medio que pueden tener un origen inflamatorio infeccioso. Derrame pleural bilateral. Engrosamiento septal bilateral, de aspecto congestivo. Dilatación de la arteria pulmonar. Nódulo tiroideo izquierdo de con extensión intratorácica, que se sugiere evaluar dirigidamente con ecografía.